Tomografía computada de tórax
Descripción de hallazgos: Árbol traqueo-bronquial principal permeable. Bronquiectasias cilíndricas en lóbulo medio, língula y lóbulos inferiores. No se identifica focos de condensación Ni nódulos sospechosos. Pequeño nódulo cisural derecho calcificado, benigno. Atelectasias subsegmentarias en língula, lóbulo medio y en ambas bases pulmonares. Superficies pleurales y pericardio sin alteraciones. Corazón de tamaño normal. Calcificaciones coronarias. Grandes vasos mediastínicos de trayecto y calibre normales. Ateromatosis aórtica y de los troncos supraaórticos. No se observan linfonodos mediastínicos aumentados de tamaño. Esqueleto torácico sin lesiones infiltrativas evidentes. Secuelas de fracturas costales bilaterales. Pequeña hernia hiatal por deslizamiento.
Impresión: Bronquiectasias bilaterales. Ateromatosis aortocoronaria. Hernia hiatal.